Tomografía computada de tórax
Hallazgos: Árbol traqueobronquial principal permeable. Parénquima pulmonar sin imágenes de condensación. Nódulo sólido de 7 mm paracisural izquierdo, de morfología poligonal y que posiblemente corresponde a un linfonodo intrapulmonar. (Imagen 124). No se observan otros nódulos pulmonares mayores 4 mm. Pericardio sin alteraciones. No se observa derrame pleural. Pequeña defecto de fusión del aspecto posterior del hemidiafragma izquierdo. Corazón de tamaño normal. Grandes vasos mediastínicos de trayecto y calibre normales. No se observa linfonodos mediastínicos aumentados de tamaño. Posible fractura antigua de la apófisis transversa izquierda de L1, no desplazada. No se aprecia otras lesiones óseas traumáticas ni destructivas evidentes del esqueleto torácico .
Impresión: Posible fractura antigua de la apófisis transversa izquierda de L1.